TC de tórax

Hallazgos:
Tráquea y bronquios principales permeables. Imágenes de enfisema centrolobulillar distribuidas fundamentalmente en lóbulos superiores. Banda cicatricial con bronquiectasias por tracción en la periferia del segmento lingular inferior. Pequeños nódulos pulmonares calcificados bilaterales de aspecto residual. Aorta de trayecto normal. Sus medidas son: Raíz aórtica Anillo: 28 mm Senos:34 mm Unión ST: 27 mm. Aorta ascendente 28 mm. Arco aórtico 27 mm. Aorta descendente : 26 mm. Numerosas placas calcificadas en las paredes aórticas y en el plano valvular. Corazón de tamaño normal. Pericardio fino.

Impresión:
Enfisema pulmonar. Ateromatosis aórtica